Tomografía computada de tórax

Hallazgos:
Árbol traqueo-bronquial principal permeable. Atelectasia de los segmentos basales del lóbulo inferior derecho y subsegmentarias lateral del lóbulo medio y anterior del lóbulo superior del pulmón ipsilateral. No se observan imágenes condensación ni nódulos. No se identifica derrame pleural a izquierda ni derrame pericárdico. Derrame pleural severo derecho, sin engrosamientos pleurales evidentes. Corazón de tamaño normal. Grandes vasos mediastínicos de trayecto y calibre normales. No se observan linfonodos mediastínicos aumentados de tamaño. Esqueleto torácico sin lesiones traumáticas ni infiltrativas evidentes. No se identifican los músculos pectorales a izquierda. Leve ascitis en hemiabdomen superior.

Impresión:
Derrame pleural severo a derecha, asociado a atelectasias segmentarias del lóbulo inferior y subsegmentarias de los lóbulos medio y superior ipsilaterales. Ascitis.